Tomografía computada de tórax

Hallazgos:
Vía aérea principal permeable, secreciones en el lumen de la tráquea. No se observa focos de condensación ni nódulos pulmonares de morfología petrosa. Bandas atelectásicas bibasales. Grandes vasos mediastínicos de calibre conservado. Calcificaciones parietales en el arco aórtico, aorta descendente y porción proximal de los troncos supraaórticos, no se observan calcificaciones en la aorta ascendente tubular. Corazón de tamaño normal, no se observa derrame pericárdico. Tampoco derrame pleural. No se identificaron adenopatías según criterio de tamaño. Sin lesiones óseas de carácter agresivo. Contenido hiperdenso en la porción declive del lumen vesicular. Calcificación de 3 mm hepática en el lecho vesicular. Pequeñas calcificaciones en los senos renales.

Impresión diagnóstica:
Ateromatosis aortocoronaria. Contenido hiperdenso vesicular, que se sugiere caracterizar con ultrasonido.